Antecedentes clínicos: Endocarditis infecciosa. No se cuenta con exámenes previos.
Descripción de hallazgos: Arteria pulmonar y sus ramas permeables, sin imágenes sugerentes de trombos. Tronco arterial pulmonar de calibre normal. Contraste subóptimo de la aorta torácica, se encuentra permeable. Válvula aórtica bicúspide, el velo anterior presentaba un engrosamiento algo nodular arrosariado que alcanza un tamaño máximo de 4,6 x 8 mm. No se observa colecciones perivalvulares. Dilatación de aorta ascendente, mide 44 mm. Troncos supraaórticos, tronco celíaco, arteria mesentérica superior, arterias renales y arterias coronarias permeables en el origen. Corazón aumentado de tamaño, por dilatación del VI acentuada, este además presenta engrosamiento de sus paredes. Leve cantidad líquido pericárdico. No se identifica adenopatías ni derrame pleural. Vía aérea principal permeable. No se observa focos de condensación ni nódulos pulmonares sospechosos. Catéter central derecho con extremo distal en vena cava superior. No se observa lesiones óseas destructivas.
Impresión: Válvula aórtica bicúspide, con engrosamiento nodular de uno de sus velos, lo que pudiera responder a una vegetación. Acentuada dilatación e hipertrofia ventricular izquierda. Dilatación de aorta ascendente.